Tomografía computada de tórax

Descripción de hallazgos:
Vía aérea central permeable. Enfermedad pulmonar difusa de predominio periférico y con gradiente apico-basal, con elementos de fibrosis determinados por bronquiectasias por tracción, reticulado intralobulillarl, con disminución de volumen pulmonar y ascenso de hemidiafragma derecho. Estas alteraciones presentan similar distribución y extensión que en exámenes previos, Persiste una pequeña densidad poligonal en el segmento basal posterior izquierdo sin cambios con respecto a examen previo, posiblemente lesión residual . No se observan condensaciones, derrame pleural ni neumotorax. Grandes vasos mediastínicos de trayecto y calibre normal. Corazón de tamaño normal. No se observa derrame pleural. Linfonodos prevasculares, paratraqueales, subcarinales, hiliares, en relación a cadena mamaria derecha, de hasta 9 mm de diámetro menor, sin cambios significativos respecto a estudio previo.

Impresión:
Examen sin evidencia de extensión intratorácica de su enfermedad de base. Enfermedad pulmonar intersticial con fibrosis, patrón posible UIP.